TOMOGRAFÍA COMPUTADA DE TÓRAX
HALLAZGOS: Vía aérea permeable. Tubo de traqueostomía a 48 mm de la carina, bien posicionado. Disminución del foco de condensación en el LSD, actualmente de 34 x 18 mm (último control media de 50 x 28 mm). También ha disminuido el foco de condensación del segmento basal anterior del LID. Disminución de número, tamaño y densidad de las numerosas opacidades nodulares bilaterales, la de mayor tamaño en el segmento apicoposterior del LSI. Superficies pleurales y pericárdicas sin alteraciones. Grandes vasos mediastínicos de calibre y trayecto normales, permeables. Corazón aumentado de tamaño, con crecimiento del VI, sin cambios. No se observan linfonodos mediastínicos de más de 10 mm de diámetro en su eje menor. Esqueleto torácico sin evidencia de lesiones traumáticas ni infiltrativas.
IMPRESIÓN: Disminución de extensión de focos de condensación del LSD y del LID. Disminución de tamaño, densidad y número de opacidades nodulares bilaterales respecto a examen previo. Cardiomegalia sin cambios.